TOMOGRAFÍA COMPUTADA DE TÓRAX

HALLAZGOS:
Árbol traqueo-bronquial principal permeable. Pulmones sin imágenes de condensación. Pequeños nódulos pulmonares de 3 mm, en el segmento posterior del LSD y en el segmento superior del LII (imágenes 67 y 106), sin cambios. No han aparecido nuevos nódulos pulmonares mayores de 3 mm.. Superficies pleurales y pericardio sin alteraciones. Corazón aumentado difusamente de tamaño. Aorta torácica trayecto y calibre conservados. Aumento de calibre del tronco de la arteria pulmonar que mide 30 mm, con relación Arteria Pulmonar / Aorta mayor de 1. No se observa linfonodos mediastínicos ni axilares aumentados de tamaño. Esqueleto torácico sin lesiones destructivas ni infiltrativas evidentes.

IMPRESIÓN DIAGNÓSTICA:
Pequeños nódulos pulmonares, sin cambios. Cardiomegalia. Aumento de calibre del tronco de la arteria pulmonar.